Informe de TC de tórax
Descripción de hallazgos: Ha disminuido significativamente el neumotórax bilateral al comparar con estudio previo. Persisten las imágenes de bulas bilaterales y focos de relleno alveolar sin variaciones significativas. Corazón y grandes vasos sin cambios.